TOMOGRAFÍA COMPUTADA DE TÓRAX

HALLAZGOS:
Árbol tráqueo-bronquial principal permeable. Grandes vasos mediastínicos de trayecto y calibre normal. Imágenes sospechosas de trombo en rama segmentaria basal anterior del lobulo inferior derecho y segmento anterior del lobulo superior derecho. Corazón de tamaño normal. Relación VD/VI menor a 1. Pulmones bien insuflados, sin sombras de condensación ni nódulos. No se observa derrame pleural. No se observa linfonodos mediastínicos aumentados de tamaño. Aumento de tamaño de la glándula tiroídes, con varios nódulos hipodensos y calcificaciones en su espesor.

IMPRESIÓN:
Imagenes sugerentes de tromboembolia pulmonar. Bocio multinodular.